Informe de TC de tórax
Hallazgos: Engrosamiento parietal concéntrico de la tráquea subglótica adyacente a la traqueostomía. La cánula traqueal bien situada. No se observan soluciones de continuidad de la tráquea. Pequeñas imágenes hipocaptantes de ambos lóbulos tiroideos y aumento de atenuación del tejido adiposo adyacente, sin colecciones superficiales. Árbol bronquial principal permeable, con escasas secreciones en ambos bronquios principales. Bronquiectasias de predominio en lóbulos inferiores. Disminución de leve de la densidad de las opacidades pulmonares bilaterales, con similar distribución. Aparición de retículo y retracción en el parénquima comprometido. Derrame pleural bilateral leve cuantía. No se observa neumotórax. Corazón de tamaño normal. No se observa derrame pericárdico. Pequeña imagen quística de 16 mm, en el espesor del tejido adiposo prepericárdico del mediastino anterior. Grandes vasos mediastínicos de trayecto y calibre normales. Adenopatías retrotraqueales, paratraqueales inferiores derechas e hiliares izquierdas de hasta 11 mm. Sonda de alimentación avanzada hasta estómago. No se observan lesiones óseas de aspecto agresivo. Quiste hepático simple.
Impresión: Engrosamiento parietal de la tráquea subglótica, adyacente al ingreso de la cánula y cambios superficiales secundarios a la traqueostomía. Leve disminución de la densidad las opacidades pulmonares, aparición de retículo y retracción. Ligero derrame pleural bilateral. Pequeña imagen quística del mediastino anterior. Adenopatías de la retrotraqueales, paratraqueales inferiores e hiliares.